INFORME DE TC DE TÓRAX

DESCRIPCIÓN DE HALLAZGOS:
Examen limitado por adquisición en espiración y artefacto de movimiento. Vía aérea principal permeable. Moderado derrame pleural bilateral mayor a derecha, sin signos de organización. Atelectasia completa del lóbulo inferior derecho y parcial del lóbulo inferior izquierdo. No se observa condensaciones. Aumento de calibre del tronco de la arteria pulmonar, mide 33 mm. Placas de ateroma calcificadas aórticas y en los troncos supraaórticos. Corazón aumentado de tamaño, principalmente por crecimiento de la aurícula izquierda. Extensas calcificaciones en el anillo mitral y en el trayecto de las arterias coronarias. Leve derrame pericárdico. No se observa adenopatías. Catéter de hemodiálisis yugular derecho con extremo distal en aurícula derecha y catéter central derecho con extremo distal en vena cava superior. No se observa lesiones óseas destructivas. En los músculos de la región dorsal inferior izquierda se observa una lesión nodular ovalada de aproximadamente 14 cm en su eje mayor en el plano axial, bien delimitada, con densidad de tejido adiposo y calcificaciones lineales centrales. Cálculos calcificados en el lumen vesicular. Calcificación esplénica. Nódulos hipodensos de aspecto quístico en relación al riñón derecho.

IMPRESIÓN:
Moderado derrame pleural bilateral mayor a derecha. Cardiomegalia. Dilatación de la arteria pulmonar. Extensa ateromatosis aortocoronaria. Signos de valvulopatía mitral. Leve derrame pericárdico. Colelitiasis.